Informe de TC de tórax
Descripción de hallazgos: Árbol tráqueo-bronquial principal permeable. Grandes vasos mediastínicos de trayecto y calibre normales. Pulmones bien insuflados, sin imágenes de condensación. Nódulo calcificado derecho de 3 mm e izquierdo de 2 mm, benignos. Imagen quística de 15 mm en el lóbulo inferior derecho. No se observa derrame pleural. No se observa linfonodos mediastínicos aumentados de tamaño. Defecto de llene central en la rama basal común del lóbulo inferior izquierdo compatible con trombo. Corazón de tamaño normal. Relación VD/VI menor a1. Tronco de la arteria pulmonar mide 25 mm.
Impresión: Signos de tromboembolismo pulmonar segmentario izquierdo sin signos de sobrecarga ventricular.